Tomografía computada de tórax

Hallazgos:
Examen está técnicamente limitado por artefactos de movimiento. La tráquea presenta una morfología en vaina de sable, lo cual se asocia en ocasiones a EPOC. A nivel del estrecho torácico superior se identifica un área de menor calibre en el plano coronal, bilateral, que deja un lumen de 6 mm en el eje latero-lateral x 20 mm en el eje anteroposterior. El área de sección a este nivel es de 1.8 cm2. No hay evidencias de engrosamiento parietal. Linfonodos mediastínicos de tamaño conservado. Arteria pulmonar de calibre aumentado, presenta un diámetro de 33 mm a nivel del tronco. Resto de grandes vasos mediastínicos de trayecto y calibre normales. Vías venosas centrales yugular y subclavia derecha con extremo a nivel de la vena cava superior. Corazón con tamaño en límite superior de la normalidad. Calcificaciones en arterias coronarias y en arteria subclavia izquierda. Sonda cruzando el esófago que alcanza el estómago, la que a nivel de la hipofaringe se enrolla sobre sí misma. Derrame pleural bilateral de moderada cuantía, levemente mayor a derecha. Focos de condensación y aumento de atenuación en vidrio esmerilado bilaterales de distribución parcheada, peribroncovascular y perférico. Condensaciones-atelectasia de los segmentos basales posteriores bilaterales de ambos lóbulos inferiores. En el segmento basal y lateral del lóbulo inferior derecho se identifica una opacidad nodular, de 12 mm de diámetro aproximadamente. Signos de Daño hepático crónico. Ascitis.

Impresión:
Focos de condensación y vidrio esmerilado bilateral no específicos, que puede estar en contexto de un proceso inflamatorio-infeccioso. Derrame pleural bilateral de moderada cuantía. Opacidad nodular basal derecha de naturaleza indeterminada. Traquea en vaina de sable con estenosis leve que se sugiere correlacionar con pruebas funcionales.